Informe de TC de tórax
Descripción de hallazgos: Árbol traqueo-bronquial principal permeable. Pulmones adecuadamente insuflados, sin imágenes de condensación. Tenues opacidades nodulares centrolobulillares del pulmón izquierdo principalmente en língula, segmento apicoposterior del LSI y segmento superior del LII, de ubicación peribroncovascular, algunas con morfología de árbol en brotes. Discretas opacidades reticulares basales posteriores derechas. Bandas atelectásicas lingulares. Nódulo sólido triangular de base pleural de 6 mm en el segmento superior LII, (imagen 68), con aspecto de linfonodo intrapulmonar. Nódulo de 5 mm de contorno mal delimitado en el lóbulo inferior izquierdo (imagen 99). Superficies pleurales y pericardio sin alteraciones. Corazón de tamaño normal. Grandes vasos mediastínicos de trayecto y calibre normales. Placas ateromatosas calcificadas de la aorta y vasos supraaórticos. Calcificaciones del anillo valvular aórtico. No se observan linfonodos mediastínicos aumentados de tamaño. Esqueleto torácico sin lesiones traumáticas ni infiltrativas evidentes. Pequeña hernia hiatal. Calcificación en el espesor del tejido mamario remanente izquierdo.
Impresión: Opacidades centrolobulillares del pulmón izquierdo compatible con una bronquiolitis infecciosa. Bandas atelectásicas lingulares. Ateromatosis aórtica y vasos supraaórticos. Pequeña hernia hiatal.